TC de tórax

Descripción de hallazgos:
Traquea y bronquios permeables, de calibre normal. No se observan focos de condensación. Numerosos nódulos pulmonares bilaterales, ovalado bien definidos y de distintos tamaños, el mayor de ellos se 6 mm en el lóbulo superior izquierdo (imagen 108). Superficies pleurales normales, sin derrame. Dilatación de la aorta ascendente de calcio en la pared aórtica y arteria pulmonar de calibre conservado. Corazón de tamaño normal. Linfonodos hiliares y mediastínicos de tamaño normal. No se identifican lesiones óseas.

Impresión diagnóstica:
Nódulos pulmonares bilaterales compatibles con metástasis. Aterosclerosis aórtica y coronaria.